TC de tórax

Descripción de hallazgos:
Árbol traqueo-bronquial principal permeable. No se observa imágenes de condensación ni nódulos sospechosos. Pequeños nódulos bilaterales de hasta 4 mm. Bandas atelectásicas subsgmentarias bibasales. Pericardio sin alteraciones. Corazón de tamaño normal. Calcificaciones en arterias coronarias. El tronco arteria pulmonar mide 31 mm. Restantes vasos mediastínicos de calibre normal. Vía venosa central derecha con extremo distal en aurícula derecha. Adenopatías prevasculares, cervicales inferiores y mamarias internas izquierdas de hasta 12 mm. Alteración difusa de la estructura ósea, con lesiones líticas costales bilaterales y en cuerpos vertebrales asociadas a componente de partes blandas que se extiende al tejido adiposo extrapleural, fracturas costales y acuñamiento de T7 y aplastamiento de T8 y hundimiento de la plataforma superior de T9, T12 y L1. También se observa una lesión esclerótica expansiva en el noveno arco costal posterior izquierdo. Nódulos bien definidos con densidad de partes blandas paravertebrales bilaterales de hasta 12 mm a la altura de T9.

Impresión:
Nódulos paravertebrales bilaterales, pudieran corresponder a plasmocitomas. Compromiso óseo difuso según lo descrito, que impresiona contexto de enfermedad de base. Adenopatías cervicales inferiores, mamarias internas y mediastínicas izquierdas. Leve aumento de calibre del tronco de la arteria pulmonar. Ateromatosis coronaria.